Informe de TC de tórax
Descripción de hallazgos: Pulmones hipoinsuflados y artefacto de movimiento respiratorio. Vía aérea principal permeable, con secreciones traqueales distales, en bronquios principal izquierdo y subsegmentarios en los lóbulos inferiores. Leve engrosamiento bronquial bilateral. Focos de condensación y opacidades en vidrio esmerilado en los lóbulos inferiores, predominantemente en las regiones posteriores de los segmentos basales. Nódulos redondeados bien definidos ubicados en todos los segmentos pulmonares, de distribución aleatoria y mayor número en las bases; el mayor en el segmento basal medial del lóbulo inferior derecho, mide 17 mm (imagen 195). No se observa derrame pleural ni pericárdico. Corazón de tamaño normal. Extensa ateromatosis coronaria. Grandes vasos mediastínicos de calibre normal. Ateromatosis aórtica y de vasos supraaórticos. Adenopatía periesofágica inferior de 10 mm y paracardíaca derecha de 6 mm. No se identifican lesiones óseas de aspecto agresivo. Lesión lítica de 6 mm en el cuerpo vertebral C6, no agresiva. Discreta disminución de altura de los cuerpos vertebrales T4 y T12. Tiroides de tamaño normal. Discreto engrosamiento parietal del esófago torácico. Hígado de contorno nodular, con aumento del tacudadoy densidad normal. Presenta más de 15 lesiones focales hipodensas de hasta 50 mm en los segmentos V-VI. Vesícula con calcificación parietal y cálculos. Adenopatías en el ligamento gastrohepático de hasta 10 mm.
Impresión: Opacidades en los segmentos posteriores de ambos lóbulos inferiores que pueden corresponder a neumonia multifocal en evoluciòn. Nódulos pulmonares bilaterales compatibles con metástasis. Adenopatías periesofágica inferior, paracardíaca derecha y en el ligamento gastrohepático. Fractura de los cuerpos vertebrales T4 y T12. Cirrosis hepática asociado a lesiones focales hepáticas de naturaleza indeterminada. Vesícula en porcelana, asociado a colecistolitiasis. Ateromatosis aortocoronaria y de vasos supraaórticos.